HALLAZGOS: Examen técnicamente adecuado, con buena opacificación de la arteria pulmonar y sus ramas. Se observan multiples defectos de llene que comprometen ambos troncos arteriales pulmonares bilaterales, extendiéndose en forma multisegmentaria y bilateral, con predominio de ambos lóbulos inferiores. En el parenquima pulmonar de ambos segmentos basales posteriores se aprecian opacidades cuneiformes de base pleural, marginadas por parénquima con densidad de vidrio esmerilado, compatibles con focos de infarto de mayor extensión a izquierda. Tronco de la arteria pulmonar de 22 mm de diámetro, en rango normal. Aumento del tamaño del ventrículo derecho, con relación VD/VI mayor a 1. Grandes vasos mediastínicos sin alteraciones. No se observan linfonodos mediastínicos aumentados de tamaño. Superficies pleurales y pericardio sin alteraciones. Árbol traqueo-bronquial principal permeable. Esqueleto torácico sin lesiones.
IMPRESIÓN: Tromboembolisno pulmonar bilateral masivo, asociado a áreas de infarto parenquimatoso, según lo descrito y signos de sobrecarga ventricular derecha.